HALLAZGOS:
Árbol tráqueo-bronquial principal permeable. No se identifica focos de condensación. En el segmento lateral del lóbulo inferior derecho se observa un nódulo subsólido de 5 mm (imagen 178). Nódulo sólido de 7 mm en el segmento basal lateral del lóbulo inferior izquierdo (imagen 190). Pequeños nódulos calcificados menores de 3 mm en lóbulo inferior izquierdo (imagen 169) benignos. Superficies pleurales y pericardio sin alteraciones. Corazón de tamaño normal. Calcificaciones en arterias coronarias. Grandes vasos mediastínicos de calibre y trayecto habituales. No se identifica linfonodos mediastínicos mayores a 10 mm. Esqueleto torácico sin lesiones traumáticas ni infiltrativas.

IMPRESIÓN:
Nódulo sub sólido en el lóbulo inferior derecho. Se sugiere controlar en 3 meses. Nódulo pulmonar izquierdo de naturaleza indeterminada. Ateromatosis coronaria.